INFORME DE TC DE TÓRAX
HALLAZGOS: Examen técnicamente adecuado, con buena opacificación de la arteria pulmonar y sus ramas. El árbol arterial pulmonar es visible hasta las ramas interlobares de forma bilateral, no se observa defectos de llene proximales compatibles con trombos. A derecha e izquierda, las ramas arteriales de los segmentos basales laterales y posteriores de los LLII aparecen amputadas por extenso compromiso metastásico, mayor que en estudio previo, con múltiples nódulos y masas pulmonares, pleurales y en pared torácica bilaterales, las de mayor tamaño peribroncovasculares. Tronco de la arteria pulmonar de 35 mm de diámetro. Cámaras cardiacas de tamaño conservado, con relación VD/VI < 1. Leve ateromatosis aórtica. Derrame pleural bilateral, mayor a derecha. Árbol traqueobronquial principal permeable. Resto del examen sin variaciones significativas.
IMPRESIÓN: Examen sin evidencias de tromboembolismo pulmonar. Extenso compromiso neoplásico pulmonar, pleural y de pared torácica, significativamente mayor que en examen previo. Resto del examen sin variaciones significativas.